TOMOGRAFÍA COMPUTADA DE TÓRAX

HALLAZGOS:
Grandes vasos mediastínicos de trayecto y calibre normal. Corazón de tamaño normal. No se observa derrame pericardico. No se observa linfonodos mediastínicos aumentados de tamaño. Árbol tráqueo-bronquial principal permeable. Pulmones bien insuflados con algunas pequeñas áreas en vidrio esmerilado en segmentos superiores de los lóbulos inferiores, y en lóbulo superior y medio derechos. No se observa derrame pleural.

IMPRESIÓN:
Opacidades en vidrio esmerilado en parénquima pulmonar de posible etiología inflamatoria-infecciosa.